Antecedentes: Miositis y vasculitis en estudio. No se cuenta con exámenes previos.
Hallazgos: Vía aérea principal permeable. No se observa focos de condensación ni nódulos pulmonares sospechosos. Tampoco se identifica signos de enfermedad pulmonar intersticial. No se observa derrame pleural ni pericárdico. Grandes vasos mediastínicos permeables y de calibre normal. Corazón de tamaño normal. No se observa adenopatías. Pequeño linfonodo retrocrural derecho de 7 mm, inespecífico. Esqueleto torácico sin lesiones infiltrativas son neumáticas.
Impresión diagnóstica: Sin hallazgos patológicos.